Hallazgos:
Árbol tráqueo-bronquial principal permeable. No se observan imágenes de condensación ni nódulos pulmonares mayores a 4 mm. Tenues bandas atelectásicas basales izquierdas. Han aparecido tenues opacidades en vidrio esmerilado peribroncovasculares en el lóbulo medio y segmentos basales posterior y lateral del lóbulo inferior izquierdo. Superficies pleurales y pericardio sin alteraciones. Corazón de tamaño normal. Grandes vasos mediastínicos de calibre y trayecto habituales. Linfonodos supraclaviculares y retrocrurales sin cambios respecto a exámenes previos. Esqueleto torácico sin lesiones infiltrativas evidentes. Reservorio de quimioterapia subcutáneo pectoral izquierdo con extremo distal en vena cava superior. Nódulos tiroídeos sin cambios significativos.

Impresión:
Focos de vidrio esmerilado en lóbulo medio y lóbulo inferior izquierdo, posiblemente de origen inflamatorio. Resto del examen sin cambios respecto a estudios previos.